Informe de TC de tórax

Hallazgos:
Árbol traqueo-bronquial principal permeable. Algunas secreciones traqueales. Pulmones sin imágenes de condensación. Estabilidad de los múltiples nódulos pulmonares sólidos bilaterales de predominio subpleural, los cuales exhiben similar tamaño y densidad respecto al estudio de 2010, lo que sugiere benignidad. Aparición de un pequeño nódulo sólido en segmento anterior del lóbulo superior izquierdo de 3 mm (imagen 68) y de otros nódulos en vidrio esmerilado, como p.ej. uno peribronquial de 5 mm en el segmento posterior del lóbulo superior derecho (imagen 68) y otros de 4 mm en segmento apical del lóbulo superior derecho (imagen 35) y en segmento apicoposterior de lóbulo superior izquierdo (imagen 46). Enfisema centroacinar de predominio en ambos lóbulos superiores y que ha aumentado respecto a estudio previo. Superficies pleurales y pericardio sin alteraciones. Corazón de tamaño normal. Escasas calcificaciones en coronarias. Grandes vasos mediastínicos de trayecto y calibre normales. Ateromatosis aórtica y de vasos supraaórticos. Tronco de la arteria pulmonar de 27 mm. No se observan linfonodos mediastínicos aumentados de tamaño. Esqueleto torácico sin lesiones infiltrativas. Espondilosis dorsal.

Impresión diagnóstica:
Han aparecido un pequeño nódulo sólido derecho y nódulos en vidrio esmerilado, de naturaleza indeterminada. Estabilidad de los restantes múltiples nódulos pulmonares conocidos respecto a estudio de 2010, lo que sugiere benignidad. Enfisema pulmonar centroacinar, que ha progresado respecto a estudio previo. Ateromatosis coronaria, aórtica y de vasos supraaórticos.